HALLAZGOS: Árbol traqueo bronquial principal permeable. Hay signos de una lobectomía lingular. Neumotórax izquierdo de leve cuantía, asociado a enfisema de las partes blandas de pared torácica y cuello, leve cantidad de líquido en espacio post neumonectomía y distribuido por el plano pleural a izquierda. Fractura conminuta con un fragmento óseo aguzado en el sexto arco costal izquierdo, asociado a un hematoma adyacente. Opacidad pulmonar parenquimatosa en banda en lóbulo inferior izquierdo. Enfisema pulmonar de carácter moderado. No observo derrame pleural a derecha. Aorta torácica con calcificaciones parietales también presentes en las arterias coronarias. Mínimo derrame pericárdico.